Hallazgos: Árbol tráqueo-bronquial principal permeable. Imágenes lineales secuelares en ambos lóbulos superiores. Grandes vasos mediastínicos de trayecto normal. Aumento de diámetro de la arteria pulmonar, mide 33 mm a nivel del tronco. Ateromatosis calcica aortica. Pulmones bien insuflados, sin imágenes de condensación. Atelectasias subsegmentarias bibasales. Pequeños nodulos pulmonares calcificados de aspecto benigno. Nódulo sólido de 5 mm en segmento lateral del lóbulo medio. Nódulo sólido de 5 mm en segmento posterior del superior derecho. Tres nódulo de 4 mm, 7 mm y 5 mm en segmento apical derecho. Cuatro pequeños nódulos menores de 2 mm en segmento apicoposterior y anterior del lóbulo superior izquierdo y en segmento superior de la língula. No se observa derrame pleural. Placas pleurales basales derechas calcificadas. No se observa linfonodos mediastínicos aumentados de tamaño. Corazón de tamaño aumentado. Tiroides con imagines nodulares además de calcificaciones gruesas.
Impresión diagnóstica: Nódulos calcificados descritos de naturaleza benigna. Pequeños nódulos pulmonares sólidos de naturaleza indeterminada. Cardiomegalia. Aumento de diámetro de la arteria pulmonar ¿hipertensión pulmonar? Bocio multinodular, con calcificaciones gruesas. Ateromatosis calcica aortica y coronaria. Placas pleurales sugerentes de enfermedad pleural en relacion a asbesto.